Hallazgos:
Examen técnicamente adecuado, con buena opacificación de la arteria pulmonar y sus ramas. Se observan defectos de llene intraluminales en las ramas arteriales pulmonares de los segmentos basal posterior derecho y basal lateral izquierdo, compatibles con trombos. Tronco de la arteria pulmonar de 25mm de diámetro. Cámaras cardiacas de tamaño conservado, con relación VD/VI < 1. No se observa derrame pericárdico. Grandes vasos mediastínicos sin alteraciones. Adenopatías supraclaviculares izquierdas (1L) de hasta 25mm de diámetro. Adenopatías mediastínicas prevertebrales (3P), subcarinales (7), paraesofágicas (8). Derrame pleural laminar izquierdo. Árbol traqueo-bronquial principal permeable. Atelectasia parcial de segmentos basales bilaterales. Pequeños focos de relleno alveolar en segmentos basales izquierdo y segmento basal anterior derecho. No se observan nódulos evidentes.

Impresión diagnóstica:
Tromboembolismo pulmonar segmentario basal bilateral. Adenopatías mediastínicas y supraclaviculares izquierdas. Derrame pleural laminar izquierdo. Atelectasia parcial de segmentos basales bilaterales. Pequeños focos de relleno alveolar en segmentos basales izquierdo y segmento basal anterior derecho, de aspecto inespecífico.